TOMOGRAFÍA COMPUTADA DE TÓRAX

HALLAZGOS:
Aorta torácica de calibre y trayecto conservados en todos sus segmentos. No se observa flap de disección, hematomas murales ni engrosamientos parietales. Orígenes de los troncos supraaórticos, arterias coronarias, tronco celíaco, arteria mesentérica superior y arterias renales permeables. Válvula aórtica tricúspide. Las medidas de la aorta son las siguientes (en mm): Segmento Medida Anillo valvular aórtico 23 x 25 Porción sinusal 31 x 33 x 33 Unión sino-tubular 33 x 33 Aorta ascendente proximal 34 x 35 Aorta ascendente distal 31 x 31 Arco aórtico transverso 31 x 32 Arco aórtico distal 29 x 28 Istmo 27 x 28 Aorta descendente 25 x 26 Aorta infradiafragmática 26 x 26 Aorta a la altura del tronco celíaco 26 x 25 Aorta a la altura de la arteria mesentérica superior 23 x 21 Aorta a la altura de las arterias renales 23 x 22 Aorta infrarrenal 22 x 20 Tronco de la arteria pulmonar de 27 mm de diámetro. Placas ateromatosas parcialmente calcificadas en el arco y la aorta descendente, las arterias coronarias, en el origen de la subclavia izquierda y en el tronco braquiocefálico. Corazón de tamaño normal. Linfonodos mediastínicos de tamaño normal. Superficies pleurales y pericardio sin alteraciones. Árbol traqueo-bronquial principal permeable. Bronquiectasias cilíndricas en los lóbulos inferiores, de predominio a izquierda. Pulmones sin imágenes de condensación ni nódulos sospechosos. Atelectasias subsegmentarias basales izquierdas. Esqueleto torácico sin lesiones. Pequeña hernia hiatal por deslizamiento.

IMPRESIÓN:
Ateromatosis cálcica aorto-coronaria y de vasos supraaórticos. Bronquiectasias bibasales. Pequeña hernia hiatal.